INFORME DE TC DE TÓRAX
HALLAZGOS: Traquea y bronquios permeables, de calibre conservado. Parénquima pulmonar de estructura normal, sin focos de condensación. No se observan nódulos sospechosos. No se observa derrame pleural. No se observan lesiones óseas destructivas.
IMPRESIÓN DIAGNÓSTICA: Examen sin hallazgos significativos.